TC de tórax
Descripción de hallazgos: Árbol traqueo-bronquial permeable. Pulmones adecuadamente insuflados. No se observa nódulos sospechosos ni imágenes de condensación. Bronquiectasia sacular en el segmento superior del lóbulo inferior izquierdo. Banda atelectásica basal izquierda. Escasas opacidades irregulares en la periferia del lóbulo medio y lóbulo inferior derecho, inespecíficas. No se observa derrame pleural ni pericárdico. Corazón de tamaño normal. Grandes vasos mediastínicos de calibre y trayecto normal. Placa de ateroma calcificada previo a bifurcación de tronco arterial braquiocefálico y otras placas marginales pequeñas en cayado aórtico y aorta descendente. No se observa linfonodos mediastínicos aumentados de tamaño. Esqueleto torácico sin lesiones traumáticas ni destructivas. Pequeña hernia hiatal por deslizamiento. Quistes parapiélicos renales izquierdos.
Impresión: Bronquiectasia del lóbulo inferior izquierdo. Ateromatosis de tronco braquiocefálico y aórtica.